Informe de TC de tórax
Hallazgos: Árbol tráqueo-bronquial principal permeable. Tubo endotraqueal con extremo a 44 mm de la carina. Algunas secreciones en bronquio fuente derecho. Focos de condensación y atelectasia que comprometen gran parte de los lóbulos inferiores, mayor a derecha. Bronquiectasias y bronquiolectasias por tracción asociadas a retículo intralobulillar y algunas áreas de vidrio esmerilado, de predominio periférico y basal. Posible foco de panalización en el lóbulo inferior izquierdo. Enfisema paraseptal y, en menor medida, centrolobulillar, de predominio en lóbulos superiores. Nódulos calcificados de hasta 4 mm en el lóbulo inferior izquierdo, posiblemente broncolitos. No se observa nódulos pulmonares sospechosos. No se observa derrame pleural. Grandes vasos mediastínicos de trayecto normal. Tronco de la arteria pulmonar de calibre aumentado hasta 32 mm. Aorta ascentedente de 36 mm Aorta descendente de 25 mm. No se observa linfonodos mediastínicos mayores de 10 mm. Corazón de tamaño normal.
Impresión: Focos de condensación de los lóbulos inferiores, compatible con neumonia multifocal. Enfisema y enfermedad pulmonar difusa con elementos de fibrosis pulmonar. Tronco de arteria pulmonar aumentado de tamaño.